Antecedentes clínicos:
Sospecha de cáncer de colon, etapificación.

Hallazgos:
Vía aérea principal permeable. No se observa focos de condensación. Pequeños nódulos pulmonares derechos (imágenes 54, 149, 184) de hasta de hasta 5 mm. Tenues opacidades en vidrio esmerilado periféricas en lóbulos superior e inferior a derecha de lóbulo superior izquierdo, inespecíficas. No se observa derrame pleural. Grandes vasos mediastínicos de calibre conservado, con calcificaciones parietales aórticas. Corazón de tamaño normal. Calcificaciones coronarias. No se identifica adenopatías mediastínicas, hiliares ni axilares. Leve acuñamiento anterior del cuerpo vertebral L1, de aspecto degenerativo.

Impresión:
Pequeños nódulos pulmonares derechos de naturaleza indeterminada.